Informe de TC de tórax
Hallazgos: Tráquea y bronquios principales permeables. En el segmento apicoposterior del lóbulo superior izquierdo se observa nódulo subsólido de aproximadamente 54 mm de extensión, con broncograma aéreo, de bordes espiculados, que contactan la superficie pleural. Se aprecia otro nódulo en vidrio esmerilado del segmento superior del lóbulo inferior derecho de 11 mm (imagen 159). No se observa condensaciones. Pequeñas imágenes quísticas aéreas periféricas en el segmento basal posterior del lóbulo inferior derecho, inespecíficas. Neumotórax loculado intercisural apical derecho. No se observa derrame pleural. Grandes vasos mediastínicos de calibre y trayecto normal. Placa de ateroma hipodensa de superficie ulcerada en el arco aórtico. Corazón de tamaño normal. Cambios degenerativos de columna dorsal. No se observan lesiones expansivas. Pequeños nódulos hipodensos tiroideos bilaterales. Pequeña hernia hiatal por deslizamiento. Linfonodos mediastínicos de tamaño normal. Pequeño linfonodos hiliares, inespecíficos.
Impresión: Nódulo subsólido del lóbulo superior izquierdo sospechoso de neoplasia primaria pulmonar. Nódulo en vidrio esmerilado del lóbulo inferior derecho, de carácter indeterminado. Neumotórax loculado apical derecho. Ateromatosis aórtica. Pequeños nódulos tiroideos. Pequeña hernia hiatal.